TC de tórax
Descripción de hallazgos: Tráquea y bronquios principales permeables. Pulmones hipoinsuflados. Persiste pequeño nódulo de 4 mm. en el segmento apical del lóbulo superior derecho, sin cambios respecto a estudio previo. Persisten imágenes lineales de aspecto residual en segmento posterior del lóbulo superior derecho. Arteria pulmonar, aorta y vasos supraaórticos de calibre y trayecto conservado. En el mediastino anterior se observa remanente tímico, sin cambios. No observo linfonodos mediastínicos aumentados de tamaño. Corazón de tamaño normal. Dilatación de esófago, de similares característicos a estudio anterior.
Impresión: Control de Ca. Testicular. Pequeño nódulo pulmonar derecho, sin cambios respecto a estudio anterior.